TC de tórax

Hallazgos:
Tráquea y bronquios principales permeables. Engrosamiento de las paredes bronquiales de predominio central. No se observa imágenes de condensación ni nódulos sospechosos. Tenues densidades micronodulares en vidrio esmerilado en el segmento superior del lóbulo inferior derecho, de aspecto inflamatorio de la vía aérea pequeña. Atelectasias subsegmentarias lineales bibasales y en segmento inferior de la língula. Tenue retículo periférico bibasal, sin panalización, con leve engrosamiento septal. No se observa derrame pleural ni pericárdico. Corazón de tamaño normal. Grandes vasos mediastínicos de trayecto y calibre conservado. No se aprecia linfonodos mediastínicos aumentado de tamaño. Esqueleto torácico sin lesiones de aspecto agresivo. Reservorio quimioterapia en región pectoral derecha con extremo distal de catéter en vena cava superior.

Impresión:
Examen sin evidencia de metástasis. Tenue retículo subpleural bibasal, que puede traducir enfermedad pulmonar intersticial inicial.